TC de tórax
Hallazgos: Examen técnicamente adecuado, con buena opacificación de la arteria pulmonar y sus ramas. Defectos de llene en las ramas arteriales pulmonares para los segmentos posterobasal del lóbulo inferior derecho y anterior del lóbulo superior derecho, compatibles con trombos. Tronco de la arteria pulmonar de 24 mm de diámetro. Cámaras cardiacas de tamaño conservado, con relación VD/VI < 1. Grandes vasos mediastínicos sin alteraciones. Adenopatías paraesofágica izquierda y retrocrural derecha, sin cambios. Ha aparecido derrame pleural leve izquierdo. Superficie pericárdica sin alteraciones. Árbol traqueo-bronquial principal permeable. Pulmones sin imágenes de condensación. Atelectasias bibasales. Los nódulos descritos previamente no presentan cambios. Esqueleto torácico sin lesiones. Leve neumoperitoneo.
Impresión: Examen con evidencias de tromboembolismo pulmonar subsegmentario derecho. Leve derrame pleural izquierdo. Atelectasias bibasales. Leve neumoperitoneo.